INFORME DE TC DE TÓRAX
HALLAZGOS: Árbol traqueo bronquial principal permeable. En el parénquima pulmonar persisten incontables lesiones sólidas y en vidrio esmerilado en forma irregulares en ambos campos pulmonares, y las de mayor tamaño son, una presente en el segmento superior del lóbulo inferior derecho de 5.7 cm y una bilobulada periférica de 6 cm en segmento anterior de este mismo lóbulo. No se observa derrame pleural, leve engrosamiento pleural superior derecho, sin variación respecto a examen previo. No se observa adenopatías mediastínicas. Aorta y arteria pulmonar de calibre normal. Catéter de quimio terapia en pared torácica superior derecha, extremo distal a nivel de vena cava superior. No observo alteraciones pericárdicas.
IMPRESIÓN: Control de enfermedad neoplásica diseminada, sin variaciones significativas respecto a control previo.